Informe de TC de tórax
Hallazgos: Ascenso diafragmático derecho. Árbol bronquial principal permeable, con signos de segmentectomía basal derecha. Engrosamiento bronquial difuso que compromete hasta ramas subsegmentarias. Bronquiectasias cicatriciales de lóbulo inferior derecho. Atelectasias subsegmentarias basales derechas de aspecto post quirúrgico y engrosamiento pleural ipsilateral de aspecto cicatricial. Bandas atelectásicas lingulares y de lóbulo medio subsegmentaria. No se observan imágenes de condensación. Nódulo sólido de 4 mm en el segmento superior del lóbulo inferior izquierdo (imagen 68). Pericardio sin alteraciones. Corazón de tamaño normal. Grandes vasos mediastínicos de trayecto conservado. Leve dilatación de la aorta ascendente que mide 41 mm. El tronco de la arteria pulmonar mide 29 mm. No se observan linfonodos mediastínicos aumentados de tamaño. No se observan lesiones óseas traumáticas ni destructivas en el esqueleto torácico. Irregularidad de arcos costales póstero-laterales inferiores del hemitórax derecho de aspecto post quirúrgico.
Impresión diagnóstica: Engrosamiento bronquial difuso, de aspecto inflamatorio. Nódulo del lóbulo inferior izquierdo, de aspecto indeterminado.